INFORME DE TC DE TÓRAX

DESCRIPCIÓN DE HALLAZGOS:
Vía aérea central permeable. No se observa focos de condensación ni nódulos sospechosos. No se observa derrame pleural ni pericárdico. Corazón de tamaño normal. Calcificaciones de las arterias coronarias. Grandes vasos mediastínicos de calibre normal. Placas de ateroma parcialmente calcificadas de troncos supraaórticos, arco aórtico y aorta descendente. No se observa adenopatías mediastínicas, hiliares ni axilares. Pequeñas calcificaciones puntiformes en el espesor del tejido glandular de la mama derecha. No se observa lesiones óseas infiltrativas. Espondilosis dorsal. Muy pequeños nódulos hipodensos tiroideos bilaterales. Hernia hiatal por deslizamiento, con fondo gástrico ascendido tórax.

IMPRESIÓN DIAGNÓSTICA:
Sin evidencia de diseminación torácica. Ateromatosis aortocoronaria. Hernia hiatal.